Tomografía computada de tórax
Antecedentes clínicos: Sepsis de foco no precisado. Se debe comparar con tomografía previa de 4 noviembre de 2017.
Hallazgos: Tubo traqueal bien situado. Al comparar con estudio anterior ha disminuido el compromiso inflamatorio peribronquial y de la vía aérea distal. Se ha agregado un foco de condensación en el segmento basal posterior del lóbulo inferior derecho, peribronquial y periférico. Cambios fibrosos basales posteriores bilaterales. Bronquiectasias en el segmento anterior del lóbulo superior derecho. Se ha resuelto el derrame pleural bilateral. Aorta torácica de trayecto y calibre conservado. Placas de ateroma en la pared aórtica y arterias coronarias. Aumento de calibre del tronco de la arteria pulmonar, mide 34 mm. Corazón de tamaño normal. Vía venosa derecha con extremo en vena cava superior. Vía venosa izquierda en el tronco braquiocefálico. Circulación colateral en el mediastino. No se observan adenopatías hiliares o mediastínicas. Sonda enteral avanzada al abdomen. Estructura ósea sin lesiones destructivas o infiltrativas.
Impresión: Disminución de los signos inflamatorios peribronquiales y de bronquiolitis infecciosa. Foco de condensación en el lóbulo inferior derecho que no estaba presente en el estudio anterior. Resolución del derrame pleural bilateral. Aumento de calibre de la arteria pulmonar